TC de tórax

Hallazgos:
Árbol traqueo-bronquial principal permeable. Nódulo hipodenso en la pared anterior de la tráquea de 6 x 14 mm, que no se modifica tras la tos. Pulmones adecuadamente insuflados, sin imágenes de condensación ni nódulos sospechosos. No se identifica derrame pleural ni neumotórax. Corazón de tamaño normal. Pericardio sin alteraciones. Grandes vasos mediastínicos de trayecto y calibre normales. No se observa linfonodos mediastínicos aumentados de tamaño. Esqueleto torácico sin lesiones traumáticas ni infiltrativas evidentes. Catéter de derivación con trayecto subcutáneo en el hemitórax derecho.

Impresión:
Nódulo traqueal anterior derecho, indeterminado.